TC de tórax
Descripción de hallazgos: En el presente control nuevamente son visibles múltiples masas y nódulos pulmonares bilaterales con marcada vascularización en su periferia y necrosis central, el de mayor tamaño a nivel del LM. La masa del LM mide 80 mm (imagen 103), al igual que en estudio previo. Nódulo del LSI mide 30 mm (imagen 46) sin cambios respecto a estudio previo. Nódulo periférico del LSD mide 24 mm (imagen 43) sin cambios respecto a estudio previo. No observo lesiones pulmonares nuevas. Adenopatía mediastínica paratraqueal de 30 mm (imagen 62), sin cambios con respecto a estudio previo. Derrame pleural derecho, laminar, no evidente en estudio previo. No observo derrame pleural izquierdo, así como tampoco derrame en pericardio. No ha variado la lesión de pared torácica izquierda, que compromete el tercer arco costal. Resto del estudio sin cambios significativos.
Impresión: Control de enfermedad neoplásica diseminada, con múltiples implantes pulmonares bilaterales, nódulo de la pared torácica, y enfermedad nodal mediastínica, que no presentan variaciones significativas al comparar con estudio previo. Mínimo derrame pleural derecho.